Tomografía computada de tórax
Hallazgos: Árbol traqueobronquial principal permeable. Pulmones adecuadamente insuflados, mínimo enfisema. Corazón y grandes vasos de calibre y trayecto normal, moderada ateroma de la aorta torácica y los troncos supraaórticos con moderada estenosis del origen de la subclavia izquierda. No hay adenopatías mediastínicas. No hay derrame pleural ni pericárdico.
Impresión: Sin evidencia de diseminación torácica. Ateroma de la aorta torácica y ramas supra aórticas.